Tomografía computada de tórax
Hallazgos: Árbol traqueo-bronquial principal permeable. Se observan dos Nódulos en el segmento anterolateral de lóbulo inferior izquierdo (imagen 340), otro nódulo en el segmento basal lateral del lóbulo inferior derecho (imagen 329), todos ellos de hasta 3 mm, sin cambios respecto a estudios previos. Tenues bandas atelectásicas subsegmentarias basales posteriores izquierdas. Tenues opacidades parenquimatosas apicales derechas, de aspecto cicatricial. Adenopatía supradiafragmática derecha de 10 mm (imagen 240), la cual ha aumentado de tamaño con respecto a previo en el que medía 5 mm, y con respecto a ellos tomografía precedente en que medía 8 mm. Superficies pleurales y pericardio sin alteraciones. Corazón de tamaño normal. Grandes vasos mediastínicos de trayecto y calibre normales. Escasas placas de ateroma calcificado de la aorta. Extenso compromiso óseo metastásico, las lesiones visibles en tomografía computada se encuentran a nivel del esternón y vertebrales, no observando cambios significativos, la lesiones costales y escapulares tienen escasa representación en tomografía. Incidentalmente se observa aumento de tamaño nodular de la glándula tiroides.
Impresión diagnóstica: Adenopatía supradiafragmática derecha, de mayor tamaño. Implantes óseos, sin cambios evidentes a esta modalidad estudio. Nódulos pulmonares bilaterales, sin cambios respecto a estudio previo.